Informe de TC de tórax

Hallazgos:
Árbol traqueo bronquial principal permeable. Engrosamiento difuso de las paredes bronquiales. No se observa condensación ni nódulos mayores de 4 mm. Superficies pleurales y pericardio sin alteraciones. Corazón de tamaño normal. Aorta y arteria pulmonar de trayecto y calibre normal. Calcificaciones parietales aórticas y en válvula aórtica. No se observa linfonodos mediastínicos aumentados de tamaño. Esqueleto torácico sin lesiones traumáticas ni infiltrativas evidentes.

Impresión diagnóstica:
Examen sin evidencias de diseminación intratorácica. Ateromatosis aórtica.